TOMOGRAFÍA COMPUTADA DE TÓRAX
HALLAZGOS: Arteria pulmonar de calibre normal, adecuadamente contrastada. No se observan defectos de llene sugerentes de tromboembolismo pulmonar. Aorta permeable de calibre normal, con placas ateromatosas principalmente a nivel del arco. No se observa linfonodos mediastínicos aumentados de tamaño. Corazón de tamaño normal. Árbol tráqueo-bronquial principal permeable. Ascenso del hemidiafragma derecho, asociado a bandas atelectásicas subsegmentarias basales. Opacidades en vidrio esmerilado en lóbulo inferior izquierdo que pudiesen ser de origen hipoventilatorio. No se observa derrame pleural ni neumotórax.
IMPRESIÓN: Examen negativo para tromboembolismo pulmonar. Ateromatosis aortica. Ascenso del hemidiafragma derecho.